TC de tórax
Hallazgos: Árbol traqueo bronquial principal permeable. Como variante anatómica se observa un pequeño bronquio naciendo de la pared medial del bronquio intermediario a derecha, asociado a una fisura accesoria. Las arterias bronquiales son de calibre normal. No se observa bronquiectasias. Parénquima pulmonar de transparencia conservada. No hay derrame pleural. Estructuras vasculares mediastínicas (aorta y arteria pulmonar) de calibre normal. Corazón de tamaño normal. No hay alteraciones pericárdicas.
Impresión diagnóstica: Bronquio accesorio (cardíaco) asociado a una fisura accesoria. No se observa otras alteraciones.